TOMOGRAFÍA COMPUTADA DE TÓRAX
HALLAZGOS: Árbol traqueo bronquial principal permeable. No se observa focos de condensación. Pequeño nódulo de 3 mm en el plano cisural menor (imagen 121), sin variaciones. No han aparecido otros nódulos. Superficies pleurales y pericardio sin alteraciones. Persiste ascenso del hemidiafragma izquierdo. Corazón de tamaño normal. Grandes vasos mediastínicos de calibre y trayecto conservado. Placas de ateroma calcificadas y calcificadas en la pared de la aorta. No se observa linfonodos mediastínicos mayores a 10 mm. Ha aparecido un linfonodo axilar izquierdo de 16 mm en el eje mayor. Esqueleto torácico sin lesiones traumáticas ni infiltrativas evidentes. Reservorio de quimioterapia pectoral derecho con extremo distal en vena cava superior. Aumento volumen y densidad de los planos subcutáneo y muscular de la región pectoral izquierda, visto en exámenes anteriores.
IMPRESIÓN: Pequeño nódulo pulmonar derecho conocido, sin variaciones. Pequeña adenopatía axilar derecha, inespecífica.